INFORME DE TC DE TÓRAX

DESCRIPCIÓN DE HALLAZGOS:
Aorta torácica de calibre y trayecto conservados en todos sus segmentos. Alcanza un calibre máximo de 25 mm a nivel de la aorta torácica ascendente. No se identifican flaps de disección ni zonas de estenosis. Tronco de la arteria pulmonar de 15 mm de diámetro. Corazón de tamaño normal. Algunas burbujas en cavidades derechas que pueden estar en contexto de cateterización. No se observan linfonodos mediastínicos aumentados de tamaño. Leve cantidad líquido pericárdico. Moderado derrame pleural bilateral de densidad líquida, con componente intercisural a derecha. Atelectasias del lóbulo inferior izquierdo y subsegmentarias basales derechas y del lóbulo superior derecho. Árbol traqueo-bronquial principal permeable. Pulmones sin imágenes categóricas de condensación ni nódulos sospechosos. Esqueleto torácico sin lesiones infiltrativas ni destructivas evidentes. Catéteres venosos yugular y epicutáneo derechos con extremos distales insinuados en aurícula derecha. Catéter venoso izquierdo con extremo distal en vena cava superior. Sondas enterales avanzadas al abdomen.

IMPRESIÓN DIAGNÓSTICA:
Moderado derrame pleural bilateral. Atelectasia del lóbulo inferior izquierdo y subsegmentarias derechas.